Informe de TC de tórax
Hallazgos: Tumor renal izquierdo. No se cuenta con exámenes previos. Hallazgos. Vía aérea principal permeable, con secreciones en el lumen de la tráquea. Leve engrosamiento bronquial. Trazas de enfisema pulmonar centroacinar. No se observa focos de condensación. Atelectasia en banda en la língula. Nódulo pulmonar sólido en el segmento lateral del lóbulo medio de 6 mm (imagen 194). No se observa derrame pleural. Grandes vasos mediastínicos permeables. Calcificaciones parietales aórticas y en el origen de los troncos supraaórticos. Nódulo hipodenso tiroideo derecho. Linfonodos retrocrurales derechos de hasta 7 mm y paraaórtico derecho de 9 mm. Corazón de tamaño normal, no se observa derrame pericárdico. Algunas imágenes hipodensas en el esqueleto torácico pequeñas, en arcos costales determinan destrucción de la cortical. Nódulo sólido que protruye del plano cutáneo de la pared torácica anterior derecha paramediana, de 9 mm, inespecífico.
Impresión diagnóstica: Nódulo pulmonar del lóbulo medio, de naturaleza indeterminada. Pequeñas adenopatías retrocrurales derechas y paraaórtica derecha. Ateromatosis aórtica. Pequeñas imágenes hipodensas en arcos costales, inespecíficas. Nódulo tiroideo derecho.